Descripción de hallazgos: Vía aérea central permeable. Discreto aumento de grosor de las paredes bronquiales segmentarias y subsegmentarias.No se identifican tapones mucosos bronquiales. No se observan bronquiectasias. No se observa foco de condensación ni zonas de alteración de los coeficientes de atenuación del parénquima pulmonar. Estructuras vasculares mediastínicas de trayecto y calibre normales. Corazón de tamaño normal. Pericardio fino.. No se observa linfonodos mediastínicos aumentados de tamaño.